Hallazgos: Los nódulos del lóbulo inferior derecho y lóbulo superior izquierdo, ambos menores de 4 mm, no presentan cambios. Tráquea y bronquios principales permeables. Estructuras vasculares mediastínicas de trayecto y calibre normal. No se observa linfonodos mediastínicos aumentados de tamaño Remanente tímico en mediastino anterior, sin cambios. Corazón de tamaño normal. Pericardio fino.
Impresión: Pequeños nódulos pulmonares que cumplen criterios de benignidad (estables en tamaño en dos años de control).